Hallazgos:
Tráquea y bronquios principales permeables. En el parénquima pulmonar se visualiza numerosos nódulos no calcificados con un diámetro inferior a 3 mm, por lo menos 5 en el lóbulo superior derecho., dos en el lóbulo medio y dos en el lóbulo inferior derecho, dos nódulos visibles en el lóbulo inferior izquierdo y uno en el lóbulo superior izquierdo. Bandas atelectásicas en ambos lóbulos inferiores y lóbulo medio. Elevación del hemidiafragma derecha. No observo derrame pleural. En el mediastino no se observa adenopatías. Grandes vasos mediastínicos de calibre normal. Corazón de tamaño normal. No hay derrame pericárdico.

Impresión:
Numerosos nódulos pulmonares no calcificados bilaterales. Fenómenos atelectásicos bibasales.